TC DE TÓRAX

HALLAZGOS:
Árbol traqueobronquial principal permeable. Leve engrosamiento de las paredes bronquiales. La adquisición en espiración muestran áreas de atrapamiento aéreo. Parénquima pulmonar sin imágenes de condensación. Nódulos de 3 y 6 mm en el lóbulo medio (imagen 161, 166). Superficies pleurales y pericardio sin alteraciones. Corazón de tamaño normal. Grandes vasos mediastínicos de trayecto y calibre normales. Placa calcificada en arco aórtico. No se observa linfonodos mediastínicos aumentados de tamaño. No se aprecia lesiones óseas traumáticas ni destructivas. Calcificaciones mamarias derechas.

IMPRESIÓN DIAGNÓSTICA:
Nódulos pulmonares naturaleza indeterminada. Signos de bronquiolitis obliterativa.